Hallazgos:
Vía aérea principal permeable. Ascenso del hemidiafragma izquierdo. No se observa imágenes de condensación. Densidades nodulares centrolobulillares con distribución en árbol en brote en el lóbulo inferior derecho. Dos nódulos pulmonares sólidos de 5 mm en el semento superior del lóbulo inferior izquierdo. Atelectasias subsegmentarias en lóbulo medio y lóbulos inferiores. No se observa derrame pleural ni neumotórax. Grandes vasos mediastínicos de trayecto normal. El tronco de la arteria pulmonar mide 30 mm. Corazón de tamaño normal. Linfonodos mediastínicos de tamaño normal. Masa pulmonar sólida de aproximadamente 78 x 59 x 87 mm, con densidad de tejidos blandos en el tercio anterior del hemitorax izquierdo, de bordes bien definidos, que desplaza las estructuras vasculares pulmonares, lo que sugiere origen extrapulmonar. Presenta una imagen sugerente de pediculo desde la superficie pleural mediastínica. Contacta la pared torácica aparentemente sin invadirla.

Impresión:
Masa sólida intratorácica izquierda, aparentemente extrapulmonar y pediculada. Signos de bronquiolitis infecciosa. Nódulos pulmonares izquierdos de naturaleza indeterminada.